Hallazgos:
Vía aérea principal permeable. No se observan focos de condensación pulmonares ni nódulos sospechosos. No se observa derrame pleural ni neumotórax. Corazón de tamaño normal. No se observa derrame pericárdico. Grandes vasos mediastínicos de trayecto y calibre normal. Origen común del tronco braquiocefálico y de la arteria carótida común izquierda. Placas de ateroma calcificadas de la aorta ascendente, descendente y arco aórtico. No se observan linfonodos aumentados de tamaño. Esqueleto tóracico sin lesiones traumáticas ni destructivas. Cambios degenerativos de la columna dorsal. Ascenso de la unión esofagogástrica y del fondo gástrico al tórax. Clips quirúrgicos en espesor del plano subcutáneo de la región pectoral paraesternal izquierda. Tiroides aumentada de tamaño, con pequeños nódulos hipodensos bilaterales.

Impresión diagnóstica:
Gran hernia hiatal. Bocio nodular. Ateromatosis aórtica.